TC de tórax

Hallazgos:
Secuelas de laceración pulmonar en la língula. Atelectasia subsegmentarias en lóbulo medio, língula y lóbulo inferior izquierdo. Tenues opacidades en vidrio esmerilado de predominio basal bilateral. No se observa rasgos de condensación ni nódulos mayores a 4 mm. Superficies pleurales y pericardio sin alteraciones. Corazón de tamaño normal. Grandes vasos mediastínicos de trayecto conservado. Se observa una dilatación aneurismática de la aorta infrarrenal de hasta 48 mm que se sugiere estudiar dirigidamente. Placas ateromatosas calcificadas aórticas y en tronco supra aórtico. No se observa linfonodos hiliares y mediastínicos aumentados de tamaño. Fracturas costales derecha de la tercera a la décima primera costilla. Fracturas costales izquierdas desde la primer y la décimo primera costilla, algunas de ellas desplazadas y cabalgadas, desde la tercera a la novena costilla con algunos segmentos intratorácicos. Vesícula biliar con un cálculo en su interior. Riñón izquierdo disminuido de tamaño. Cambios degenerativos en la columna vertebral.

Impresión diagnóstica:
Múltiples fracturas costales bilaterales, algunas de ellas cabalgadas y con desplazamientos intratorácicos en el lado izquierdo. Secuelas de una laceración pulmonar en la língula. Atelectasia subsegmentarias según lo descrito. Áreas de tenues opacidades en vidrio esmerilado según lo descrito, de aspecto inflamatorio.. Dilatación aneurismática de la aorta abdominal infrarrenal que se sugiere estudiar dirigidamente. Ateromatosis aórtica y de los troncos supra-aórticos. Colelitiasis. Riñón izquierdo disminuido de tamaño.